ANTECEDENTES CLÍNICOS:
Disnea. Obs TEP.

HALLAZGOS:
Examen técnicamente adecuado, con buena opacificación de la arteria pulmonar y sus ramas. No se observan defectos de llene en el árbol arterial pulmonar compatibles con trombos. Tronco de la arteria pulmonar de 26 mm de diámetro. Cámaras cardíacas de tamaño conservado, con relación VD/VI < 1. Ateromatosis aórtica y de vasos supraaórticos. El resto los grandes vasos mediastínicos sin alteraciones. No se observan linfonodos mediastínicos aumentado de tamaño. Superficies pleurales y pericardio sin alteraciones. Árbol traqueo-bronquial principal permeable. Mínimo engrosamiento bronquial, principalmente de bronquios segmentarios de los lóbulos inferiores. No se observan imágenes de condensación. Algunos nódulos centrolobulillares con morfología de árbol en brote en el segmento anterior del lóbulo superior derecho. Nódulo pulmonar sólido de 5 mm en el segmento basal lateral del lóbulo inferior izquierdo (imagen 229). Lesiones óseas densas, con borde esclerótico del cuerpo vertebral de T10 y T11, de aspecto imagenológico no agresivo.

IMPRESIÓN DIAGNÓSTICA:
Examen sin evidencia de tromboembolismo pulmonar. Algunos signos de bronquiolitis infecciosa del lóbulo superior derecho. Discreto engrosamiento bronquial de lóbulos inferiores, puede tener un origen inflamatorio. Nódulo pulmonar izquierdo, de naturaleza indeterminada. Ateromatosis aórtica de vasos supraaórticos.